Informe de TC de tórax
Hallazgos: Árbol traqueobronquial principal permeable. Extensas opacidades en vidrio esmerilado, de distribución parcheada , central y periférica, con similar compromiso de lóbulos superiores e inferiores. No se observa derrame pleural ni neumotórax. Corazón de tamaño normal. No se observa derrame pericárdico. Grandes vasos mediastínicos de calibre normal. El tronco de la arteria pulmonar mide 24 mm. Ateromatosis calcificada del arco aórtico y plano valvular aórtico. Adenopatías paratraqueales derechas, subcarinales e hiliares izquierdas de hasta 12 mm. No se observan lesiones óseas de aspecto agresivo. Nefrolitiasis izquierda. Nódulo suprarrenal izquierdo de 30 mm con características de adenoma. Adenoma suprarrenal izquierdo.
Impresión: Hallazgos compatibles con neumonía viral extensa, en patrón reportado como típico de covid-19. Adenopatías mediastínicas posiblemente reactivas. Adenoma suprarrenal izquierdo.